Informe de TC de tórax
Descripción de hallazgos: Derrame pleural bilateral, de leve a moderada cuantía a izquierda y moderado a derecha, con componente intracisural. A izquierda el derrame pleural presenta signos de organización, con un lóculo lateral de mayor tamaño. Leve enfisema pulmonar bilateral mayor en lóbulos superiores. Dilataciones quísticas posiblemente de la vía aérea y pequeños quistes en lóbulo medio y en el lóbulo inferior derecho. Atelectasias segmentarias y subsegmentarias bilaterales, con mayor compromiso del lóbulo medio y de los segmentos basales del lóbulo inferior derecho. No se identifican focos categóricos de condensación. Leve engrosamiento intersticial y de los septos, particularmente en la base pulmonar izquierda. Corazón aumentado de tamaño, con marcada dilatación de ambas aurículas. Leve derrame pericárdico. Calcificaciones en arterias coronarias. Arteria pulmonar de calibre normal, no identificando defectos de llene sugerentes de trombos en este estudio no dirigido. Aorta de calibre y trayecto normales, con placas de ateroma calcificadas en cayado. No se identifican adenopatías en mediastino. Linfonodo calcificado subcarinal. Esqueleto torácico sin lesiones óseas destructivas evidentes. Cambios degenerativos de la columna dorsolumbar. En segmentos visualizados del abdomen se observa dilatación de la vena cava inferior y de las suprahepáticas. Cambios de aspecto edematoso de la pared vesicular y edema periportal, inespecífico.
Impresión: Derrame pleural bilateral, moderado a derecha y leve - moderado a izquierda, este último con signos de loculación. Cardiomegalia, con dilatación de ambas aurículas. Leve derrame pericárdico. Engrosamiento intersticial pulmonar posiblemente secundaria a congestión. Leve enfisema pulmonar. Ateromatosis aortocoronaria.